HALLAZGOS: Artefacto de movimiento, y adquisición en espiración, lo que limita la interpretación del estudio. Árbol tráqueo-bronquial principal permeable. Pequeño traqueocele en el aspecto póstero-lateral derecho de la tráquea. Opacidades en vidrio esmerilado parchadas, que pueden ser debidas a la adquisición en espiración, persisten bronquiectasias quísticas extensas en língula y lóbulo medio, que respecto a estudio previo presentan menor grosor de sus paredes, que han desaparecido algunos niveles hidroaéreos. Atelectasia cicatricial de la língula y lóbulo medio y parte de ambos lóbulos inferiores. Enfisema moderado a severo de predominio de lóbulos superiores. Superficies pleurales y pericardio sin alteraciones. Corazón de tamaño normal. Tronco de la arteria pulmonar mide 33 mm, sin cambios El resto de los grandes vasos mediastínicos es de calibre y trayecto normales. No se observan linfonodos mediastínicos mayores a 10 mm. Fracturas costales de aspecto antiguo, bilaterales. Fracturas por aplastamiento cuerpos vertebrales dorsales y lumbares, en T12 con leve retropulsión del muro posterior.
IMPRESIÓN DIAGNÓSTICA: Significativo enfisema pulmonar, bronquiectasias quísticas y atelectasia cicatricial del lóbulo medio, língula y ambos lóbulos inferiores. Las bronquiectasias descritas presentan menores cambios inflamatorios con respecto a estudio previo.